Tomografía computada de tórax
Hallazgos: Tráquea y vía aérea central permeables de calibre normal. Bronquiectasias varicosas en segmento superior del LID y cilíndricas en segmento medial del LM. Nódulo de 4 mm en LSD (imagen 26). Pequeñas placas pleurales parcialmente calcificadas en la región anterior de ambos lóbulos superiores. Corazón y vasos del mediastino de calibre y trayecto normal, ganglios calcificados en hilio pulmonar derecho. No hay derrame pleural, ni pericárdico.
Impresión: Bronquiectasias de predominio en LID. Nódulo pulmonar indeterminado. Pequeñas placas pleurales.